TC de tórax
Hallazgos: Vía aérea principal permeable. No se observa focos de condensación ni nódulos de 5 mm. No se observa derrame pleural. Grandes vasos mediastínicos de calibre conservado, permeables. Corazón de tamaño normal. No se observa derrame pericárdico. Linfonodos mediastínicos de tamaño normal. Pequeños linfonodos hiliares derechos de hasta 6 mm, inespecíficos. Esqueleto torácico sin lesiones destructivas.
Impresión: Sin hallazgos de significado patológico.